Tomografía computada de tórax
Descripción de hallazgos: Árbol traqueobronquial principal permeable. Elevación de hemidiafragma izquierdo. Pulmones sin imágenes de condensación. No han aparecido nuevos nódulos, el nódulo en vidrio esmerilado de 7 mm en segmento apicoposterior del lóbulo superior izquierdo (imagen 108), se mantiene sin cambios desde tomografía de abril de 2015. Superficies pleurales y pericardio sin alteraciones. Corazón de tamaño normal. Grandes vasos mediastínicos de trayecto y calibre normales. No se observa linfonodos mediastínicos aumentados de tamaño. Esqueleto torácico sin lesiones traumáticas ni infiltrativas evidentes. HALLAZGOS: Nódulo subsólido pulmonar izquierdo, estable en tamaño desde 2015.